Tomografía computada de tórax

Hallazgos:
Examen técnicamente adecuado, con buena opacificación de la arteria pulmonar y sus ramas. No se observan defectos de llene en el árbol arterial pulmonar compatibles con trombos. Tronco de la arteria pulmonar de 21 mm de diámetro. Cámaras cardiacas de tamaño conservado, con relación VD/VI < 1. Grandes vasos mediastínicos sin alteraciones. No se observan linfonodos mediastínicos aumentados de tamaño. Superficies pleurales y pericardio sin alteraciones. Árbol traqueo-bronquial principal permeable. Pulmones adecuadamente insuflados. Actualmente se identifica un área de condensación parcheada en LII, de mayor cuantía que en examen previo. Extensas áreas de vidrio esmerilado de predominio peribroncovascular en ambos lóbulos superiores y LID, con tendencia a la resolución de los anteriores focos de condensación. Han aparecido imágenes de árbol en brote difusas en todos los lóbulos. Resto sin variaciones.

Impresión:
Examen sin evidencias de tromboembolismo pulmonar. Focos de condensación en LII, de mayor cuantía que en examen previo. Áreas de vidrio esmerilado peribroncovasculares, en los lugares antes condensados, y signos de bronquiolitis en todos los lóbulos, en contexto de diseminación endobronquial.